INFORME DE TC DE TÓRAX

HALLAZGOS:
Árbol tráqueo-bronquial principal permeable. Grandes vasos mediastínicos de trayecto y calibre normal. Tronco de arteria pulmonar de calibre normal, mide 30mm. Enfisema paraseptal y centrolobulillar, con áreas de fibrosis, de predominio en segmentos posteriores y basales en forma bilateral, sin cambios significativos respecto a examen previo. Nódulo sólido de 7mm en el segmento basal anterior del LII, que ha aumentado de tamaño respecto a examen previo. Nódulo sólido de 8mm en el segmento anterior del LSD, que ha aumentado de tamaño respecto a examen previo. Nódulos calcificados bilaterales, menores de 5mm, sin cambios. No se observa derrame pleural. No se observa linfonodos mediastínicos aumentados de tamaño. Corazón de tamaño normal. No se observa derrame pericardico. Ateromatosis aortica.

IMPRESIÓN:
Áreas de fibrosis pulmonar y enfisema sin cambios significativos respecto a examen previo. Nódulos sólidos bilaterales que han aumentado de tamaño respecto a exámenes previos. Ateromatosis aortica.